Informe de TC de tórax

Hallazgos:
Vía aérea principal permeable. No se observa focos de condensación. Han aumentado de tamaño de los nódulos sólidos de los segmentos anterior del lóbulo superior izquierdo bibasales lateral y posterior del lóbulo inferior derecho (imágenes 132, 207 y 258), miden respectivamente 5, 10 y 9 mm y previamente medían 4,7 y 7 mm, todos presentan pequeña prolongación hacia la superficie pleural. Otros pequeños nódulos en língula y segmento basal anteromedial del lóbulo inferior izquierdo sin cambios. No han aparecido otros nódulos. Trazas de enfisema centrolobulillar. Superficie pleural, sin nódulos ni derrame. Grandes vasos mediastínicos permeables y de calibre normal. Placas de ateroma parcialmente calcificadas parietales aórticas. Corazón de tamaño conservado, no se observa derrame pericárdico. Calcificaciones en arterias coronarias. Hernia hiatal por deslizamiento. No se observa adenopatías. Reservorio de quimioterapia en región pectoral anterior izquierda, con extremo de catéter en vena cava superior. No se observa lesiones óseas destructivas.

Impresión:
Aumento de tamaño de nódulos pulmonares bilaterales. Ateromatosis aortocoronaria. Hernia hiatal.